Tomografía computada de tórax

Descripción de hallazgos:
Examen técnicamente adecuado, con buena opacificación de la arteria pulmonar y sus ramas. No se observan defectos de llene en el árbol arterial pulmonar compatibles con trombos. Tronco de la arteria pulmonar de 25 mm de diámetro. Cámaras cardíacas de tamaño conservado, con relación VD/VI < 1. Grandes vasos mediastínicos sin alteraciones. Ateromatosis aórtica. No se observan linfonodos mediastínicos aumentados de tamaño. Superficies pleurales y pericardio sin alteraciones. Árbol traqueo-bronquial principal permeable. Pulmones con adecuada transparencia, sin imágenes de condensación. Nódulo calcificado de 8 mm en el segmento anterior del LSD. Nódulo en vidrio esmerilado de 3 mm en el segmento apical del LSD. Banda atelectásica en lóbulo medio. Esqueleto torácico sin lesiones traumáticas ni infiltrativas evidentes. Las porciones visibles de abdomen muestran signos de daño hepático crónico y colelitiasis.

Impresión:
Examen sin evidencias de tromboembolismo pulmonar. Nódulo en vidrio esmerilado en LSD de naturaleza indeterminada. Ateromatosis aórtica. Signos de daño hepático crónico y colelitiasis en las porciones visibles de abdomen.